Informe de TC de tórax
Hallazgos: Árbol traqueo-bronquial principal permeable, con cánula de traqueostomia situada a 37 mm de la carina. Bronquios segmentarios basales del lóbulo inferior izquierdo ocupados por material hipodenso compatible con secreciones. Extenso foco de condensación del lóbulo inferior derecho y otro de menor tamaño en el segmento apicoposterior del lóbulo superior izquierdo. Áreas parchadas de vidrio esmerilado bilaterales, de predominio superior, inespecíficas. No se observa derrame pleural ni pericárdico. Corazón aumentado de tamaño a expensas de aurícula izquierda. Defecto de llene central en la rama arterial pulmonar para el segmento lateral del lóbulo medio, compatible con trombo. Tronco de la arteria pulmonar de 26 mm de diámetro. Ateromatosis aortica leve. La vena yugular interna izquierda es muy pequeña, lo que sugiere trombosis crónica. Linfonodos hiliares derechos de haste 9 mm de diámetro menor y linfonodo hiliar izquierdo calcificado. No se observa adenopatías mediastínicas. Catéter subclavio derecho con extremo distal en vena cava superior. Catéter pigtail derecho con extremo distal en segmento basal posterior del lóbulo inferior y pigtail izquierdo presenta extremo distal en segmento superior del lóbulo inferior. Esqueleto torácico sin lesiones traumáticas ni infiltrativas evidentes. Leve dilatación del esófago distal, con contenido líquido.
Impresión: Focos de condensación bilaterales, el de mayor tamaño en el lóbulo inferior derecho, que pueden corresponder a infección o a neumonía aspirativa. Signos de tromboembolismo pulmonar de aspecto agudo del lóbulo medio, sin signos de sobrecarga ventricular derecha. Crecimiento auricular izquierdo. Ateromatosis aortica leve.